Hallazgos: Árbol tráqueo-bronquial principal permeable. Grandes vasos mediastínicos de trayecto y calibre normal. Moderado derrame pleural derecho, asociado a atelectasia segmentarias de segmentos basales y del lóbulo medio y engrosamientos nodulares pleurales con calcificaciones que realzan tras la administración de contraste. No se observa derrame pleural o atelectasia a izquierda. Placas pleurales calcificadas bilaterales. Nódulo pulmonar de 4 mm en segmento anterior del lóbulo superior derecho. Nódulo pulmonar adosado a la pleura en segmento anterior del lóbulo superior derecho. Numerosas adenopatías mediastínicas paratraqueales derechas que forman conglomerados, de hasta 37 mm de diámetro, e hiliar ipsilateral, que comprimen el bronquio fuente derecho sin ocluirlo. Corazón de tamaño normal. Calcificaciones parietales del arco aórtico.
Impresión diagnóstica: Moderada cantidad de derrame pleural derecho asociado a engrosamientos nodulares pleurales, placas pleurales cálcicas y adenopatías hiliares y mediastínicas derechas, de aspecto neoplásico, considerar mesotelioma. Pequeño nódulo pulmonar derecho de aspecto indeterminado. Ateromatosis cálcica aórtica.